TOMOGRAFÍA COMPUTADA DE TÓRAX
DESCRIPCIÓN DE HALLAZGOS: Árbol traqueo-bronquial principal permeable. Múltiples focos de condensación y focos de vidrio esmerilado, de morfología redondeada, distribución perihiliar y periférica, asociados a áreas de engrosamiento septal con apariencia de empedrado, que comprometen todos los lóbulos pulmonares, mayor hacia los lóbulos inferiores. Atelectasias bibasales. No se observan nódulos de aspecto sospechoso. Superficies pleurales y pericardio sin alteraciones. Grandes vasos mediastínicos de trayecto y calibre normal. Adenopatía pretraqueal de 11 mm en su eje menor. No se identifican lesiones óseas de aspecto agresivo. En los segmentos visibles del abdomen se observa disminución difusa de la densidad hepática IMPRESIOÓN RADIOLÓGICA: Neumonía multifocal con patrón sugerente para COVID-19. Adenopatía mediastínica, probablemente reactiva. Esteatosis hepática.